Hallazgos:
Incontables nódulos pulmonares bilaterales de distintos tamaños, distribuidos al azar, que varían entre 3 y 8 mm de diámetro. Estos nódulos son confluentes en las regiones inferiores subpleurales formando conglomerado de mayor tamaño. En el lóbulo medio se observa una masa de 4,3 x 2,9 cm de diámetro, homogénea, de contornos bien delimitados, con una densidad de 34 UH sin uso de contraste endovenoso. Grandes vasos de trayecto y calibre conservado. Corazón de tamaño normal. Linfonodos hiliares y mediastínicos normales. En la estructura ósea destacan pequeñas lesiones líticas, lo que es más evidente en el esternón particularmente el manubrio esternal, donde se observa un compromiso difuso lítico y esclerótico que se asocia a aumento de partes blandas adyacentes. Hay un compromiso óseo costal izquierdo que también tiene aumento de partes blandas asociado. Numerosas lesiones focales hepáticas de distintos tamaños, de hasta 4,3 cm de diámetro con aspecto de implantes secundarios.

Impresión:
Metástasis pulmonares. Masa en el lóbulo medio. Metástasis óseas. Metástasis hepáticas.